Tomografía computada de tórax
Hallazgos: Vía aérea principal permeable, con tubo traqueal a 44 mm de la carina. Similar extensión y evolución a condensación de gran parte de las opacidades pulmonares bilaterales; con aparición de retículo y bronquiolectasias por tracción, asociado a disminución del volumen pulmonar de forma bilateral. Leve derrame pleural bilateral no loculado, mayor a izquierda, de similar cuantía. Cardiomegalia global. No se observa derrame pericárdico. Tronco de la arteria pulmonar de 27 mm, sin cambios. Aorta permeable y de calibre normal, con ateromatosis. Adenopatías mediastínicas, hiliares bilaterales y paracardíaca derecha de hasta 16 mm (paratraqueal inferior derecha), de mayor tamaño. No se observan lesiones óseas de aspecto agresivo. Catéteres yugular y epicutáneo derechos, ambos con sus extremos distales en vena cava superior, sin cambios. Sonda enteral con extremo distal en la primera porción duodenal. Edema del tejido celular subcutáneo del aspecto anterolateral de la pared torácica. Adyacente a la glándula tiroides se observa un aumento de densidad mal delimitado, que ha rechazado parcialmente el lóbulo tiroideo derecho y pudiera corresponder a una colección. Aumento de densidad del tejido adiposo y leve engrosamiento el plano cutáneo anterior, posiblemente secundario al prono.
Impresión diagnóstica: Evolución a condensación de la mayoría de las opacidades pulmonares, con aparición de algunos elementos de fibrosis y disminución del volumen pulmonar, hallazgos esperables para la evolución de la enfermedad (etapa fibroproliferativa). Leve derrame pleural bilateral no loculado. Cardiomegalia. Mayor tamaño de las adenopatías mediastínicas e hiliares. Engrosamiento del plano adyacente al lóbulo tiroideo derecho ¿Colección?